HALLAZGOS:
Aorta permeable en todos sus segmentos, presenta escasas placas de ateroma calcificadas parietales. No se observa flap de disección. Engrosamiento parietal circunferencial de la aorta desde el arco hacia distal hasta 2 mm, con mayor compromiso del segmento abdominal, que se extiende al tronco celíaco, arteria mesentérica superior y arteria renal izquierda, determinando disminución de calibre de estas ramas viscerales hasta un lumen filiforme, con leve dilatación hacia distal. No se identifica la arteria renal derecha. Destaca también engrosamiento parietal del seno de Valsalva derecho, que se extiende al segmento proximal de la arteria CD. El tronco izquierdo es un vaso corto, de calibre normal; arteria circunfleja permeable, arteria DA filiforme. No se observan cambios inflamatorios del tejido adiposo adyacente a la aorta torácica o troncos principales. Troncos supraaórticos permeables y de calibre normal. Orígenes de las arterias coronarias normales, permeables. Corazón aumentado de tamaño por dilatación de las cámaras izquierdas. El VI presenta adelgazamiento e hipodensidad subendocárdica de la pared septal en los tres tercios e inferobasal. No se observa derrame pericárdico. También llama la atención disminución de calibre de las arterias axilares y segmento proximal de arterias braquiales. Tronco de la arteria pulmonar de calibre normal, mide 28 mm, sin trombos. No se identifican adenopatías ni derrame pleural. Vía aérea principal permeable. Bandas atelectásicas bibasales. No se observa focos de condensación ni nódulos sospechosos. Catéter central periférico izquierdo con extremo distal insinuado en vena cava superior. Sin lesiones óseas de carácter agresivo. Extremo de pigtail en la pelvis renal izquierda.

IMPRESIÓN:
Hallazgos compatibles con arteritis aórtica, de arterias coronarias y ramas viscerales, sin signos inflamatorios actuales. Dilatación de cámaras cardíacas izquierdas y secuela de infarto septal e inferobasal del VI. Ateromatosis aórtico.